Tomografía computada de tórax

Hallazgos:
Se logra adecuado contraste a nivel de arteria pulmonar y ramas segmentarias. No se observan defectos de llene sugerentes de trombos. Arteria pulmonar a nivel de la bifurcación de calibre normal. Cámaras cardiacas de tamaño normal, sin desviación de septo y con relación VD/VI menor a 1. Árbol tráqueo-bronquial principal permeable. Grandes vasos mediastínicos de trayecto y calibre normal. Ateromatosis cálcica de aorta y sus ramas principales. Pulmones con imágenes en vidrio esmerilado bilateral de predominio peribroncovascular asociado a derrame pleural bilateral y engrosamiento de intersticio axial y periférico. Atelectasias pasivas subsegmentarias basales. Se observan linfonodos aumentados de tamaño aortopulmonar aislado de 12mm y paratraqueal derecho de 12mm.

Impresión:
Examen negativo para tromboembolismo pulmonar. Signos de congestión pulmonar y derrame pleural bilateral compatible con edema pulmonar cardiogénico. Linfonodos mediastínicos aumentados de tamaño.